Descripción de hallazgos:
Tráquea y bronquios principales permeables, de calibre normal. Múltiples focos en vidrio esmerilado algunos de ellos de morfología redondeada, con predominio periférico y compromiso de todos los lóbulos pulmonares. Pequeña atelectasias subsegmentarias bibasales. No se observan derrame pleural ni neumotórax. Adenopatía subcarinal de hasta 18 mm. Inmediatamente a caudal a esta, se identifica otra adenopatía con calcificación en cáscara de huevo de 14 mm. Corazón de tamaño normal. Sin derrame pericárdico. Grandes vasos mediastínicos de trayecto y calibre normal. Ateromatosis calcificada en aorta y vasos coronarios. Esqueleto torácico sin lesiones infiltrativas ni traumáticas evidentes. Cambios degenerativos de columna vertebral. Anquilosis de los cuerpos vertebrales C6 y C7. Incidentalmente se identifica múltiples imágenes redondeadas de contornos calcificados y centro hipodenso en la vesícula, compatible con cálculos. Disminución difusa del la densidad del parénquima hepático, sugerente de esteatosis.

Impresión:
Hallazgos descritos son altamente sugerentes de neumonía por covid-19. Adenopatías subcarinales, una de ellas con calcificación en cáscara de huevo. Ateromatosis aortocoronaria. Esteatosis hepática. Colelitiasis. Anquilosis de los cuerpos vertebrales C6 y C7.